Informe de TC de tórax

Hallazgos:
Árbol tráqueo-bronquial principal permeable. Grandes vasos mediastínicos de trayecto y calibre normal. Pulmones bien insuflados, sin imágenes de condensación. Nódulo sólido espiculado en segmento basal medial derecho de 11mm. Nódulos menores a 5 mm ubicados en: Segmento posterior de lóbulo superior derecho : 1. Segmento lateral de lóbulo medio :1. Segmento anterior de lóbulo inferior derecho 1. Opacidades agrupadas en arbol en brote en segmentos posterior del LSD y lateral del LM. No se observa derrame pleural. Linfonodos mediastínicos aumentados de tamaño paratraqueal inferior a derecha, subcarinal, aortopulmonar y en hilio derecho, de hasta 13 mm., no confluentes. Corazón de tamaño normal.

Impresión:
Nódulo de aspecto neoplásico en lóbulo inferior derecho. Adenopatias hiliar derecha y mediastinicas. Múltiples nódulos indeterminados.